Informe de TC de tórax

Hallazgos:
Tráquea y bronquios principales permeables, de calibre normal. Focos de opacidad en vidrio esmerilado bilaterales de distribución predominante periférica y algunas peribroncovasculares con compromiso de ambos lóbulos superiores, de la língula y de ambos lóbulos inferiores. Además se observan focos de condensación hacia el aspecto posterior y basal de ambos lóbulos inferiores, siendo mayores a izquierda. No se aprecia derrame pleural significativo ni pericárdico. Corazón de tamaño normal. Grandes vasos mediastínicos de calibre y trayecto conservados. Linfonodos mediastínicos menores de 10 mm. Esqueleto torácico sin lesiones infiltrativas evidentes. Glándula tiroides con una pequeña proyección hacia el aspecto posterior del lóbulo derecho, inespecífica. Pequeños granulomas calcificados hepáticos y esplénicos.

Impresión:
Hallazgos descritos altamente sugerentes de Neumonía Covid 19.